Tomografía computada de tórax

Hallazgos:
Tráquea y bronquios principales permeables y de calibre normal. No se observan nódulos pulmonares. Compromiso parenquimatoso de aspecto intersticial difuso en ambos pulmones, caracterizados por la presencia de opacidades lineales irregulares, aumento de densidad en vidrio esmerilado, ambos de distribución cortical, retículo intralobulillar y bronquiectasias por tracción, hallazgos que son más destacados en las regiones inferiores. Se observan también algunas zonas de panalización escasas y de distribución parcheada. Escasas opacidades nodulares periféricas. No se observan áreas de atrapamiento aéreo. Grandes vasos de configuración y calibre normal. Leve ateromatosis aórtica. Corazón de tamaño normal. Linfonodos mediastínicos aumentados de tamaño, el mayor de ellos de 11 mm en situación paratraqueal derecha.

Impresión:
Examen sin hallazgos sugerentes de diseminación secundaria intratorácica. Signos de enfermedad pulmonar intersticial difusa que dado sus características podría corresponder a una UIP o una NSIP tipo fibrosa. Se sugiere considerar evaluación histológica.